TC de tórax
Hallazgos: Examen técnicamente adecuado, con buena opacificación de la arteria pulmonar y sus ramas. No se observan defectos de llene en el árbol arterial pulmonar compatibles con trombos. Tronco de la arteria pulmonar de 26 mm de diámetro. Cámaras cardiacas de tamaño conservado, con relación VD/VI < 1. Grandes vasos mediastínicos trayecto y calibre normales. ateromatosis aórtica y coronaria. No se observan linfonodos mediastínicos aumentados de tamaño. Superficies pleurales y pericardio sin alteraciones. Árbol traqueo-bronquial principal permeable. Pulmones adecuadamente insuflados, múltiples focos de vidrio esmerilado y algunas condensaciones, algunas de ellas de morfología redondeada y de distribución predominantemente periférica, que comprometen todos los lóbulos pulmonares, con mayor compromiso en el lóbulo inferior izquierdo. Imágenes osteolíticas difusas en el esqueleto torácico, similar al estudio previo. Vesícula biliar distendida, con cálculos de hasta 4 mm. Aumento del calibre del cuerpo y cola pancreàtica, parcialmente visible, asociado a aumento de la atenuación del tejido adiposo peripancreático.
Impresión diagnóstica: Examen sin evidencias de tromboembolismo pulmonar. Neumonía multifocal con patrón sugerente de COVID-19. Compromiso osteolítico difuso. Ateromatosis aórtica y coronaria. Colecistolitiasis. Engrosamiento difuso del cuerpo y cola del páncreas, que puede estar en contexto de pancreatitis aguda.